Tomografía computada de tórax
Descripción de hallazgos: Árbol traqueobronquial principal permeable, con leve engrosamiento bronquial difuso. No se observa focos de condensación ni nódulos pulmonares de aspecto sospechoso. Tampoco signos de enfermedad pulmonar intersticial. Banda parenquimatosa calcificada en la língula, posiblemente secuelar. No se identifica derrame pleural. Grandes vasos mediastínicos de calibre normal. Corazón de tamaño normal. No se observa derrame pericárdico. No se observa linfonodos mediastínicos aumentados de tamaño. No se identifican lesiones óseas de aspecto agresivo. Pequeña hernia hiatal. Disminución difusa de la densidad hepática.
Impresión: Pequeña hernia hiatal. Esteatosis hepática difusa.